INFORME DE TC DE TÓRAX

DESCRIPCIÓN DE HALLAZGOS:
Árbol traqueo-bronquial principal permeable, con tubo endotraqueal insunuado en el bronquio derecho. Catéter venoso central derecho con extremo en vena cava superior. Focos de condensación - atelectasias bibasales. Superficies pleurales y pericardio sin alteraciones. No se observa neumotórax ni derrame pleural. Corazón de tamaño normal. Grandes vasos mediastínicos de trayecto y calibre normales. No se observan linfonodos mediastínicos aumentados de tamaño. Esqueleto torácico sin lesiones traumáticas ni infiltrativas evidentes.

IMPRESIÓN DIAGNÓSTICA:
Focos de condensación bibasales. Nota: Se informa posición del tubo endotraqueal a la enfermera [NOMBRE].